TC DE TÓRAX

HALLAZGOS:
Árbol tráqueo-bronquial principal permeable. No se observa imágenes de condensación. Atelectasias subsegmentarias en segmentos basales. No han aparecido nódulos sospechosos. Nódulos calcificados y nódulo sólido de 2mm (imagen 121) del LSD, sin cambios. Engrosamientos y calcificaciones pleurales bilaterales post pleurodesis, sin variaciones. No se observa derrame pleural. Pericardio sin alteraciones. Corazón de tamaño normal. Grandes vasos mediastínicos de trayecto normal. Placa ateromatosa parcialmente calcificada que determina estenosis en origen de la arteria subclavia derecha, mantiene adecuado flujo distal, no muestra cambios Si bien algunos linfonodos han disminuido de tamaño, en particular una paratraqueal superior derecha (de 10mm a 7mm) , la adenopatía hiliar derecha (de 17mm a 15mm) y algunas axilares izquierdas, Han aparecido numerosas adenopatías infra claviculares bilaterales, paraórticas y una nueva retrocural derecha (7mm). También se observa aumento del tamaño de algunas adenopatías axilares bilaterales, alcanzando las de mayor tamaño 12. y 15 mm a derecha e izquierda respectivamente. Adenopatía retrocrural derecha de 11 mm y las restantes adenopatías mediastínicas visibles, mantienen similar tamaño. Esqueleto óseo torácico sin lesiones infiltrativas. Reservorio de quimioterapia en región pectoral izquierda con extremo distal en el tronco venoso braquiocefálico izquierdo.

IMPRESIÓN DIAGNÓSTICA:
Control de Ca ovárico, con tendencia al aumento en el número y tamaño de algunas adenopatías según lo descrito. Las adenopatías hiliar derecha, paratraqueal superior derecha y algunas axilares han disminuido de tamaño. Resto del estudio sin cambios significativos.